Hallazgos: Vía aérea principal permeable. No se observa focos de condensación, ni nódulos pulmonares sospechosos. No se observa derrame pleural. Grandes vasos mediastínicos permeables y de calibre conservado. Corazón de tamaño normal. Linfonodos mediastínicos de tamaño normal. Falta de fusión de la apófisis transversa izquierda de L1, formando una pseudoartrosis a este nivel. Acuñamiento de cuerpo vertebral dorsal T7, con adecuado alineamiento del muro posterior.
Impresión: Acuñamiento de cuerpo vertebral T7.